TC de tórax

Hallazgos:
Árbol traqueo bronquial principal permeable. Pulmones adecuadamente insuflados. No se observa imágenes de consolidación pulmonar ni nódulos pulmonares. Superficies pleurales y pericárdica sin alteraciones. Grandes vasos mediastinínicos de grosor y trayecto normales. Corazón de tamaño normal. Placas ateromatosas calcificadas aorticas y coronarias. No se observan linfonodos aumentados de tamaño. Cambios degenerativos en columna dorsal. Esqueleto torácico sin lesiones traumáticas ni infiltrativas.

Impresión:
Examen sin evidencias de diseminación secundaria. Ateromatosis aorto-coronaria. Cambios degenerativos en columna dorsal